TC de tórax
Hallazgos: Tráquea y bronquios permeables. Engrosamiento bronquial bilateral. Tenue patrón de atenuación en mosaico bilateral, que se acentúa con los cortes en espiración. Engrosamiento subpleural y de septos interlobulillares, más evidente en el lóbulo inferior derecho. Leve derrame pleural izquierdo. Grandes vasos del mediastino de trayecto y calibre conservado. Ateroesclerosis aórtica. Corazón aumentado de tamaño a expensas de las cavidades izquierdas. Leve derrame pericárdico. Linfonodos hiliares y mediastínicos de tamaño normal.
Impresión: Cardiomegalia. Signos de edema pulmonar intersticial. Leve derrame pleural izquierdo. Signos de enfermedad inflamatoria de la vía aérea y cambios obstructivos de la vía aérea distal.